Hallazgos:
Pulmones parcialmente insuflados. Árbol traqueobronquial principal permeable. Secreción mucosa en tráquea. Respecto a estudio previo se han agregado numerosas opacidades nodulares peribronquiales y pequeños focos de relleno alveolar que comprometen principalmente el segmento apicoposterior del lóbulo superior izquierdo, la língula y el segmento anteromedial del lóbulo inferior izquierdo. Persisten los fenómenos sugerentes de fibrosis residual, caracterizados por densidades reticulares periféricas y bandas subpleurales retractiles con mayor compromiso de ambos lóbulos inferiores asociados a distorsión de la arquitectura pulmonar, disminución de volumen y algunas bronquiolectasias por tracción. No se observa derrame pleural, ni pericárdico. Grandes vasos mediastínicos de calibre normal. Corazón de tamaño normal, con Stent en DA. Menor densidad del pool vascular en cámaras cardíacas respecto al miocardio, lo que puede traducir anemia. Linfonodos mediastínicos menores de 10 mm. Esqueleto torácico sin lesiones óseas de carácter agresivo.

Impresión:
Respecto al estudio previo se han agregado densidades nodulares peribronquiales y pequeños focos de relleno alveolar en pulmón izquierdo de aspecto inflamatorio infeccioso. Considerar sobreinfección por otro patógeno. Persistencia de lesiones pulmonares que pueden traducir fibrosis residual post neumonía covid 19.